HALLAZGOS:
Tráquea y bronquios principales permeables. Aorta y arteria pulmonar de calibre normal. Se observa algunas calcificaciones parietales aórticas. Corazón de tamaño normal. No se observan linfonodos mediastínicos mayores de 10 mm. Pulmones bien insuflados. Leve enfisema paraseptal y centro acinar. Pequeño nódulo en el plano cisural izquierdo de 2 mm a nivel del segmento basal anteromedial del lobulo inferior izquierdo. No se observan focos de condensación ni compromiso intersticial pulmonar. No se observa derrame pleural ni pericárdico.

IMPRESIÓN:
Leve enfisema pulmonar. Pequeño nódulo paracisural del lobulo inferior izquierdo de naturaleza indeterminada.